Informe de TC de tórax
Hallazgos: Vía venosa yugular derecha con su extremo distal en vena cava superior. Sonda enteral con su extremo distal en estómago. Tráquea y bronquios principales de calibre conservado y permeables. Arco aórtico, tronco de la arteria pulmonar y vaso supra aórtico de calibre conservado. Corazón de tamaño normal. No se observa derrame pericárdico. Parénquima pulmonar de adecuada transparencia. Pequeña banda atelectásica basal izquierda. No se observa foco de condensación. No se observa derrame pleural ni neumotórax. En ventana ósea se observa barras laterales dorso lumbares, con tornillo de fijación trans pediculares en T11 y T12.
Impresión diagnóstica: Pequeña banda atelectásica basal izquierda.